Informe de TC de tórax
Descripción de hallazgos: Artefacto de movimiento que limita parcialmente la evaluación de los segmentos basales, en este contexto: Existe buena opacificación de la arteria pulmonar y sus ramas, no observando defectos de llene en el árbol arterial pulmonar compatibles con trombos. Tronco de la arteria pulmonar de 23 mm de diámetro. Cámaras cardiacas de tamaño conservado, con relación VD/VI < 1. Grandes vasos mediastínicos sin alteraciones. Árbol traqueo-bronquial principal permeable. Pulmones parcialmente insuflados, sin imágenes de condensación ni nódulos pulmonares sospechosos. Algunos linfonodos mediastínicos para-aórticos de hasta 8 mm. Linfonodos axilares bilaterales de hasta 13 mm, cervicales inferiores bilaterales y retropectorales bilaterales de hasta 8 mm. Pericardio sin alteraciones. Derrame pleural laminar izquierdo con atelectasias subsegmentarias basales ipsilaterales Esqueleto torácico sin lesiones traumáticas ni infiltrativas evidentes. Nódulo tiroideo derecho de 7 mm.
Impresión diagnóstica: Examen sin evidencias de tromboembolismo pulmonar. Derrame pleural laminar izquierdo. Nódulo tiroideo derecho.